TOMOGRAFÍA COMPUTADA DE TÓRAX

HALLAZGOS:
Se logra adecuado contraste a nivel de arteria pulmonar y ramas segmentarias. Se observa defectos de llene compatibles con trombos en tronco principal para el LID y ramas segmentarias. A izquierda se observa compromiso en rama para el LII y ramas segmentarias, y en rama para língula. Arteria pulmonar a nivel de la bifurcación de calibre normal. Cámaras cardiacas de tamaño normal, sin desviación de septo y con relación VD/VI menor a 1. Arbol tráqueo-bronquial principal permeable. Pulmones bien insuflados, sin imágenes de condensación. Nódulo de 13 mm de base pleural en segmento basal lateral de LII. Banda atelectásica basal izquierda. No se observa derrame pleural. No se observa linfonodos mediastínicos aumentados de tamaño.

IMPRESIÓN DIAGNÓSTICA:
Tromboembolismo pulmonar lobar bilateral, sin signos de sobrecarga de cavidades derechas. Nódulo pulmonar izquierdo de naturaleza indeterminada.